TC de tórax
Hallazgos: Examen técnicamente limitado Se observa dudoso defecto de llene en arteria subsegmentaria basal lateral derecha Tronco de la arteria pulmonar mide 25 mm. de diámetro. Cámaras cardíacas de tamaño conservado, con relación VD / VI menor a 1. Grandes vasos mediastínicos sin alteraciones. Aorta ascendente mide 26 mm y aorta descendente 22 mm. Linfonodos paratraqueales supero-inferior retrocrurales aumentados de tamaño. Neumotórax izquierdo de moderada a severa cuantía. Asociada atelectasia y condensación del pulmón izquierdo. Parénquima pulmonar se observa con múltiples imágenes quísticas y bronquiectasias El parénquima pulmonar del pulmón derecho presenta un patrón micronodular al azar de similar cuantía al examen previo, a lo cual se han hecho mas evidente algunos pequeños quistes periféricos de predominio en lóbulos superiores. Derrame pleural laminar izquierdo. Arbol tráqueo bronquial principal permeable. No se observan nódulos sólidos mayor a 3 mm Pequeña banda atelectasia basal en el LID. Esqueleto óseo sin lesiones. Esófago presenta una sonda enteral avanzada en segunda porción del duodeno.
Impresión: Neumotórax de moderada a severa cuantía en el pulmón izquierdo. Dudoso defecto de llene en la arteria subsegmentaria basal lateral derecha. Patrón micronodular miliar pulmonar compatible con TBC de igual cantidad que en examen previo.